HALLAZGOS: Tráquea y bronquios principales permeables y de calibre conservado. En el parénquima pulmonar se visualizan múltiples nódulos de distintos tamaños, distribuidos al azar, compatibles con implantes secundarios. Se midieron las lesiones de mayor tamaño. Una de ellas se ubica en el segmento medial del lóbulo medio, mide 1,3 cm, otra se observa en posición central en el segmento lateral del lóbulo inferior derecho, mide 8 mm. Nódulo de 12 mm en el segmento ápico-posterior del lóbulo superior izquierdo y otro de 10 mm en este mismo segmento. Nódulo de 11 mm en el segmento ántero-medial del lóbulo inferior izquierdo. No se observa derrame pleural. Grandes vasos de configuración y calibre conservado. Corazón de tamaño normal. No se observan linfonodos hiliares o mediastínicos aumentados de tamaño. En el lado derecho se observan dos nódulos cutáneos dorsales no mayores de 1 cm. Cambios post quirúrgicos en la región dorsal.
IMPRESIÓN DIAGNÓSTICA: Nódulos pulmonares múltiples compatibles con metástasis.